Informe de TC de tórax
Antecedentes: Enfermedad pulmonar intersticial con fibrosis. No se cuenta con exámenes para comparar.
Hallazgos: Árbol traqueobronquial principal permeable, con escasas secreciones traqueales. Impactaciones mucosas en la vía aérea distal. Finas bandas atelectásicas bibasales. Tenues opacidades en vidrio esmerilado peribroncovasculares en la periferia del segmento lateral del lóbulo medio. Pequeño nódulo de 3 mm pericisural izquierdo, con aspecto de linfonodo (imagen 152). No se identifican nódulos sospechosos. Tampoco focos de condensación. Pequeña opacidad nodular focal alargada de 12 mm periférica del segmento superior del lóbulo inferior izquierdo (137), con pequeñas calcificaciones excéntricas, contacta la superficie pleural. No se observa signos de enfermedad intersticial. Superficies pleurales y pericárdicas sin alteraciones. Corazón de tamaño normal. Grandes vasos mediastínicos de calibre y trayecto habitual. No se identifica linfonodos mediastínicos mayores de 10 mm. Hemangioma vertebral en T6. No se identifica lesiones óseas agresivas.
Impresión: Opacidades en vidrio esmerilado del lóbulo medio que pueden corresponder a un proceso inflamatorio. Pequeña opacidad pulmonar focal del lóbulo inferior izquierdo, de naturaleza indeterminada, se sugiere controlar.